TC DE TÓRAX

DESCRIPCIÓN DE HALLAZGOS:
Árbol traqueo bronquial principal permeable. Pulmones hipoinsuflados. Pequeños focos de condensación periféricos en los lóbulos superiores y língula. Condensación y atelectasia parcial de los lóbulos inferiores. No se observa derrame pleural. Pericardio sin alteraciones. Corazón de tamaño normal. Ateromatosis cálcica de arterias coronarias. Grandes vasos mediastínicos de trayecto y calibre normales. No se observan linfonodos mediastínicos aumentados de tamaño. Esqueleto torácico sin lesiones. Importante ascitis asociada a signos de daño hepático crónico.

IMPRESIÓN DIAGNÓSTICA:
Condensación y atelectasia parcial de los lóbulos inferiores y pequeños focos de relleno alveolar bilaterales. Ateromatosis coronaria. Signos de daño hepático crónico, asociado a hipertensión portal caracterizada por ascitis.